Tomografía computada de tórax

Hallazgos:
Adecuado contraste de la arteria pulmonar y sus ramas, no se identificaron defectos de llenado que sugieran trombos. Tronco de la arteria pulmonar de calibre normal. Corazón de tamaño normal, no se observa derrame pericárdico. Calcificaciones en arterias coronarias. Leve derrame pleural izquierdo. No se observaron adenopatías. Aorta torácica permeable de calibre normal, con algunas placas de ateroma parietales no calcificadas. Vía aérea principal permeable. Leve dilatación bronquial cilíndrica bibasal. Ascenso de la cúpula frénica izquierda. Foco de condensación de densidad heterogénea y de morfología triangular periférico de base pleural en la língula. Atelectasia parcial del lóbulo inferior izquierdo. No se observa nódulos pulmonares. Sin lesiones óseas de carácter agresivo.

Impresión:
Sin evidencia de tromboembolismo pulmonar. Foco de condensación lingular que, por su morfología, pudiera corresponder a un infarto - hemorragia pulmonar o ser de origen infeccioso. Leve derrame pleural izquierdo. Ateromatosis aortocoronaria. Algunas bronquiectasias bibasales.